Informe de TC de tórax
Hallazgos: Árbol tráqueo-bronquial principal permeable. Variante anatomica en el lobulo superior derecho (cisura accesoria del cayado de la ácigos). Neumotórax marginal a derecha, con derrame pleural de escasa cuantía y algunos finos tabiques. Aumento de grosor de la pleura visceral. Bandas atelectasicas en el lobulo inferior derecho. No se observa linfonodos mediastínicos aumentados de tamaño. Corazón de tamaño normal.
Impresión: Neumotórax derecho de leve cuantía, asociado a derrame pleural tabicado. Aumento de grosor de la pleura visceral.